Tomografía computada de tórax
Hallazgos: Tráquea y árbol bronquial principal permeable. No se observan focos de condensación ni nódulos sospechosos mayores de 3 mm. Bula en segmento anterior del lóbulo superior izquierdo de 12 mm. No se observa derrame pleural. Corazón de tamaño normal. Pericardio fino.. Los grandes vasos mediastínicos son de trayecto y calibre normal. El tronco de la arteria pulmonar mide 22 mm. Linfonodos cervicales inferiores izquierdos prominentes, algunos de mayor tamaño. No se observan linfonodos mediastínicos aumentados de tamaño. Reservorio de quimioterapia, con extremo distal de catéter en vena cava superior. Discreta espondilosis dorsal. No se observan lesiones óseas agresivas. Pequeñas calcificaciones adyacentes al músculo pectoral izquierdo.
Impresión diagnóstica: Examen sin hallazgos sugerentes de diseminación torácica de primario conocido. Linfonodos cervicales inferiores izquierdos prominentes.